Tomografía computada de tórax

Hallazgos:
Vía aérea principal permeable con engrosamiento leve de la pared bronquial. No se observan focos de condensación ni nódulos sospechosos. Tenue aumento de atenuación en vidrio esmerilado inespecífico. Quistes enfisematosos bilaterales. No se observa derrame pleural ni pericárdico. Grandes vasos mediastínicos de trayecto calibre normal. Tronco arteria pulmonar 24 mm. Ateromatosis cálcica de la aorta descendente. No se observan adenopatías hiliares ni mediastínicas Corazón de tamaño normal. Nódulo tiroideo izquierdo hipodenso de 6 mm. Esofago distendido, con líquido en su interior.

Impresión:
No se observan imágenes sospechosas de neoplasia en el tórax. Leve aumento de atenuación en vidrio esmerilado bilateral inespecífico, posiblemente inflamatorio.